Descripción de hallazgos: Árbol traqueo-bronquial principal permeable. Pulmones adecuadamente insuflados, sin imágenes de condensación ni nódulos. Tenues opacidades en vidrio esmerilado en el segmento anterior del LSD y en la periferia del lóbulo medio. Superficies pleurales y pericardio sin alteraciones. Corazón de tamaño normal. Grandes vasos mediastínicos de trayecto y calibre normales. Calcificaciones parietales del arco aórtico. No se observan adenopatías hiliares o mediastínicas. Pequeño nódulo hipodenso tiroideo izquierdo de 6 mm. No se observa lesiones óseas traumáticas ni infiltrativas.
Impresión: Focos de vidrio esmerilado en el pulmón derecho inespecíficos, posiblemente inflamatorios. Pequeño nódulo tiroideo izquierdo. Ateromatosis aórtica.